Informe de TC de tórax
Antecedentes clínicos: Cáncer de mama derecha. Se dispone de tomografía computada del 23 de marzo del 2018 para comparar.
Hallazgos: Tráquea y bronquios de calibre normal, permeable. Leve engrosamiento parietal bronquial difuso. Nódulos pulmonares de 3 mm en segmento lateral del lóbulo medio (imagen 135) y en segmento basal anteromedial del lóbulo inferior izquierdo (imagen 178). No se identifica áreas de condensación. Leve engrosamiento septal subpleural, con algunas bandas parenquimatosas retráctiles en lóbulo medio y lóbulo superior izquierdo y, en menor medida, en el segmento basal anterior del lóbulo inferior derecho, pudieran corresponder a cambios post radioterapia. Muy tenue mosaico perfusión pulmonar bilateral. Discreto enfisema paraseptal en lóbulos superiores. No hay evidencias de derrame pleural. Calcificación puntiforme pleural derecha en el lóbulo superior. Corazón de tamaño y configuración normales. Arteria pulmonar de calibre normal. Aorta de calibre y trayecto normales, con placas de ateroma parcialmente calcificadas en las paredes. Catéter de quimioterapia pectoral izquierdo con extremo distal en vena cava superior. Adenopatía periesofágica de 7 mm, siendo previamente de 11 mm. No se han agregado nuevas adenopatías en mediastino ni axilares. Cambios postquirúrgicos de mastectomía derecha. No se identifica lesiones óseas. Pequeña hernia hiatal por deslizamiento.
Impresión diagnóstica: Pequeños nódulos pulmonares de naturaleza indeterminada, que no han variado de tamaño. Diminución de tamaño de adenopatía periesofágica. Resto sin variaciones que consignar.